INFORME DE TC DE TÓRAX

DESCRIPCIÓN DE HALLAZGOS:
Vía aérea principal permeable. Escasas secreciones en tráquea media e inferior. Opacidades parenquimatosas en vidrio esmerilado con engrosamiento septal liso y patrón “en empedrado” de distribución predominantemente periférica, en ambos lóbulos superiores y lóbulo medio, con pequeños focos de relleno alveolar en el segmento apical del LSD, apicoposterior del LSI y segmento lingular. Focos de condensación en los aspectos posteriores de ambos lóbulos inferiores y bandas subpleurales en segmento basal posterior del LII . No se identifica derrame pleural. Grandes vasos mediastínicos de calibre normal. Elongación de vasos supraórticos. La arteria carótida izquierda forma un tronco común con vena braquicefálica derecha, como variante. Ateromatosis cálcica de vasos supraórticos, aorta y coronarias. Corazón de tamaño normal, no se observa derrame pericárdico. Calcificación en velos valvulares aórticos. Linfonodos mediastínicos de tamaño normal. No se observa lesiones óseas de aspecto agresivo. Esteatosis hepática.

IMPRESIÓN:
Hallazgos altamente sugerentes de neumonía por COVID 19. Ateromatosis aortocoronaria y de vasos supraórticos. Esteatosis hepática.